TC de tórax

Hallazgos:
Árbol traqueo-bronquial principal permeable. Nódulo calcificado de 3 mm en el segmento lateral del lóbulo medio, benigno. No se observan nódulos sospechosos. Quistes pulmonares bilaterales, el de mayor tamaño mide 7 mm, ubicado en la língula. Leve derrame pleural bilateral, con densidad de agua, sin signos de loculación, con atelectasias pasivas subyacentes. Pericardio sin alteraciones. Corazón de tamaño normal. Ateromatosis aórtica y coronaria. Grandes vasos mediastínicos de trayecto y calibre normales. Adenopatías mediastínicas su aórtica y paratraqueal izquierda de hasta 11 mm. Tiroides aumentada de volumen con un nódulo tiroideo derecho de 7 mm. Esqueleto torácico sin lesiones traumáticas ni infiltrativas evidentes. Leve disminución del tórax contraste oral de 36.

Impresión:
Leve derrame pleural bilateral, sin signos de loculación. Quistes enfisematosos aislados. Adenopatías mediastínicas. Ateromatosis aórtica y coronaria. Bocio nodular.